Hallazgos: Árbol traqueo-bronquial principal permeable. Focos de relleno alveolar mal delimitados y vidrio esmerilado bilaterales de distribución peribroncovascular que compromete todo los lóbulos pulmonares, mayor hacia las bases. No se observa nódulos sospechosos. Pequeño nódulo calcificado basal derecho, benigno. Superficies pleurales y pericardio sin alteraciones. Corazón de tamaño normal. Grandes vasos mediastínicos de trayecto y calibre normales. Linfonodos mediastínicos menores de 10 mm. Adenopatías hiliares de hasta 12 mm a derecha. Esqueleto torácico sin lesiones traumáticas ni destructivas.
Impresión: Compromiso alveolar bilateral, que puede ser origen inflamatorio - infeccioso. Adenopatías hiliares.